HALLAZGOS:
Examen técnicamente adecuado, con buena opacificación de la arteria pulmonar y sus ramas. Defectos luminales centrales en ramas para los segmentos medial y lateral del lóbulo medio, basales del LID, apicoposterior del LSI y basal lateral del LII. Tronco de la arteria pulmonar de 31 mm de diámetro, con sus ramas derechas e izquierda de calibre aumentado. Cámaras cardiacas de tamaño conservado, con relación VD/VI < 1. Aorta de calibre normal. No se observa adenopatías mediastinicas ni hiliares. Superficies pleurales y pericardio sin alteraciones. Leve derrame pericardico. Árbol traqueo-bronquial principal permeable. Atelectasias subsegentarias bilaterales. No se observa imágenes de condensación ni nódulos sospechosos. Secuelas de fracturas costales izquierdas antiguas. Nódulo suprarrenal izquierdo de 8 mm.

IMPRESIÓN:
Tromboembolismo pulmonar agudo multisegmentario, sin signos de sobrecarga ventricular. Dilatación del tronco de la arteria pulmonar y sus ramas principales. Puede estar en contexto de hipertensión arterial pulmonar. Atelectasias subsegentarias bilaterales. Leve derrame pericárdico. Nódulo suprarrenal izquierdo, no caracterizable en este estudio.